Informe de TC de tórax
Hallazgos: Vía aérea principal permeable. Ha disminuido significativamente el compromiso condensante y en vidrio esmerilado de los lóbulos inferiores, persiste una condensación de morfología redonda en el segmento basal posterior del lóbulo inferior derecho y otras imágenes de relleno alveolar periféricas en los segmentos basal posterior y basal lateral del lóbulo inferior izquierdo. Los nódulos pulmonares sólidos de distribución aleatoria no han variado en número ni tamaño significativamente. No se observa derrame pleural. Dilatación del tronco arterial pulmonar, mide 33 mm. Corazón de tamaño conservado. Mínima cantidad líquido pericárdico. Algunos linfonodos hiliares derechos no mayores de 10 mm. Sin lesiones óseas de carácter agresivo. Discreto acuñamiento anterior del cuerpo vertebral T12. Catéter central derecho con extremo distal en vena cava superior.